TC de tórax
Hallazgos: Vía aérea principal permeable. Engrosamiento de la pared bronquial bilateral. No se observa focos de condensación. Persiste banda atelectásica retráctil del lóbulo medio de aspecto cicatricial, su componente pseudonodular ha aumentado de tamaño de 8 a 13 mm. Nódulos sólidos bilaterales, de distribución aleatoria, algunos endobronquiales, varios impresionan de menor tamaño, por ejemplo, los nódulos sólidos del segmento basal posterior de lóbulo inferior derecho (imagen 221 y 220), previamente medían 12 mm y 8 mm y ahora miden 9 mm y 5 mm, respectivamente y uno del segmento apicoposterior de lóbulo superior izquierdo se redujo de 13 a 8 mm (imagen 71). Los otros nódulos mantienen similar número y tamaño. Persisten bandas atelectásicas de aspecto cicatricial, descritas en exámenes anteriores. No presenta derrame pleural. Grandes vasos mediastínicos e hiliares de trayecto y calibre normal. Adenopatías mediastínicas descritas en examen previo han disminuido de tamaño: la subaórtica medía 27 mm y ahora mide 15 mm, paratraqueal inferior derecha medía 28 mm y ahora mide 16 mm , paratraqueal izquierda medía 24 mm y ahora mide 17 mm, subcarinal medía 27 mm y ahora mide 12 mm. Las adenopatías hiliares derechas también han disminuido de tamaño. Esqueleto torácico sin evidencia de lesiones infiltrativas. Secuelas de fracturas costales posteriores izquierdas.
Impresión: Nódulos pulmonares bilaterales, de menor tamaño respecto a estudio anterior. Disminución de tamaño de las adenopatías mediastínicas e hiliares derechas. Resto sin variaciones significativas.